Informe de TC de tórax
Hallazgos: Tráquea y bronquios principales permeables. En el lóbulo inferior derecho, se observan unas opacidades reticulares, de aspecto residual, también visible en estudio previo. Hay dos áreas de morfología nodular que se relacionan con cambios post biopsia, que también estaban presentes en estudio previo, pero que actualmente se observan de mayor diámetro, cambios que pudieran estar dado sólo por diferente grosor del corte. En el segmento antero-medial del lóbulo inferior derecho, se visualiza un nódulo de 8 mm. que previamente medía 6 mm. No han aparecido focos de condensación ni otras imágenes nodulares. Grandes vasos de configuración y calibre conservado. Corazón de tamaño normal. No se observa linfonodos mediastínicos aumentados de tamaño. Linfonodo hiliar derecho aumentado de tamaño, que era visible en exámenes anteriores desde el año 2008.
Impresión: Control Ca de colon. Focos de ocupación del espacio aéreo de morfología nodular en el lóbulo inferior derecho, en relación al área de biopsia, que si bien pueden corresponder a cambios postquirúrgicos no se puede descartar un compromiso secundario a este nivel. Nódulo pulmonar en el lóbulo inferior izquierdo de aspecto tomográfico indeterminado persistente que puede corresponder a un implante secundario.